Informe de TC de tórax
Hallazgos: Tráquea y bronquios principales permeables. El parénquima pulmonar presenta engrosamiento reticular subpleural de predominio periférico y posterior con discreto gradiente craneocaudal, asociado a bronquiectasias y bronquiolectasias por tracción. No se observa panal como rasgo predominante. Leve respeto subpleural en los segmentos basales de los lóbulos inferiores. Quistes pulmonares aislados en el lóbulo medio y leve enfisema paraseptal. No hay presencia de condensaciones ni nódulos pulmonares sospechosos. No se observa adenopatías mediastínicas. Linfonodos hiliares levemente aumentados de tamaño hasta 9 mm. No se observa derrame pleural. Aumento de tamaño del tronco de la arteria pulmonar (31 mm). Resto de grandes vasos mediastínicos de tamaño y trayecto conservado. Calcificaciones parietales en la aorta. Corazón de tamaño conservado. Calcificaciones del plano valvular aórtico. No se observa derrame pericárdico. Esófago no muestra dilatación patológica. Esqueleto óseo visible con cambios degenerativos en columna dorso lumbar. No se observa lesiones infiltrativas.
Impresión diagnóstica: Enfermedad difusa intersticial fibrosante con patrón de posible UIP. Puede corresponder a una UIP o a NSIP fibrosa. Aumento de calibre del tronco de la arteria pulmonar sugerente de hipertensión pulmonar. Pequeñas adenopatías hiliares. Ateromatosis aórtica.